TC de tórax

Descripción de hallazgos:
Tráquea y bronquios de calibre normal, permeables. Lobectomía superior derecha. No se han agregado lesiones nodulares pulmonares sospechosas ni focos de condensación. Pequeño granuloma calcificado en segmento superior del lóbulo inferior derecho, benigno. Bandas atelectásicas bibasales, sin cambios. No se ha agregado derrame pleural. Corazón de tamaño normal. Adherencia de la pared VD y pericardio al esternón. Suturas de esternotomía en línea media, continuas. Calcificaciones parietales Arteria pulmonar de 30 mm, sin variación. Aorta torácica de calibre conservado, con calcificaciones parietales. Troncos vasculares supraaórticos de configuración habitual, también presentan algunas placas calcificadas parietales. No se han agregado adenopatías mediastínicas ni hiliares. Esqueleto torácico sin lesiones agresivas evidentes. Nódulo suprarrenal izquierda, sin cambios. Nefrolitiasis puntiforme izquierda.

Impresión:
Examen sin evidencias de recidiva ni compromiso secundario de neoplasia en seguimiento. Resto del estudio sin nuevos hallazgos relevantes que consignar.